HALLAZGOS:
Tráquea y grandes bronquios permeables. Pulmones adecuadamente insuflados, sin imágenes de condensación. Pequeño nódulo sólido en el segmento anterior en el lóbulo inferior izquierdo de 3 mm de diámetro (I:223), de aspecto indeterminado. Superficies pleurales y pericardio sin alteraciones. Corazón de tamaño normal. Grandes vasos mediastínicos de trayecto y calibre normales. No se observan linfonodos mediastínicos aumentados de tamaño. No se observan lesiones óseas traumáticas ni destructivas. Calcificación del ligamento longitudinal anterior de al menos cinco cuerpos vertebrales, sugerente de DISH.

IMPRESIÓN DIAGNÓSTICA:
Pequeño nódulo pulmonar en el lóbulo inferior izquierdo según lo descrito, indeterminado.